Tomografía computada de tórax

Descripción de hallazgos:
Adecuada opacificación del tronco de la arteria pulmonar y sus ramas. No se observan defectos de llene sugerentes de trombos. El tronco de la arteria pulmonar alcanza 20 mm de diámetro. El calibre de las arterias bronquiales se encuentra dentro del rango normal. La relación entre el diámetro del ventrículo derecho y el ventrículo izquierdo es menor a 1. No se observan adenopatías mediastínicas, derrame pericárdico ni derrame pleural. Atelectasias subsegmentarias basales posterior y lateral bilateral. Pequeño nódulo basal posterior izquierdo completamente calcificado, de aspecto benigno.

Impresión:
Examen negativo para TEP. Atelectasias subsegmentarias basales posterior y lateral bilateral.